Hallazgos: Árbol tráqueo-bronquial principal permeable. Grandes vasos mediastínicos de trayecto y calibre normal. Se observan opacidades en vidrio esmerilado, asociado a patrón de perfusión en mosaico y densidades centrolobulllares sin cambios significativos respecto a examen previo. En el segmento anterior del LSD se identifican nódulos de 7 mm y 3 mm de respectivamente, sin variaciones Nódulo subpleural en segmento apicoposterior. No se observa derrame pleural. No se observa linfonodos mediastínicos aumentados de tamaño. Corazón de tamaño normal.
Impresión: Hallazgos compatibles bronquiolitis constrictiva, sin cambios respecto a examen previo. Nódulos pulmonares de naturaleza indeterminada, sin cambios.